Descripción de hallazgos: Vía aérea central permeable. No se observa focos de condensación. Atelectasia completa del lóbulo inferior derecho. Derrame pleural derecho moderado-severo, con un componente discretamente hiperdenso en su aspecto superior, puede corresponder a tejido tumoral o complicación. Corazón de tamaño normal. Grandes vasos mediastínicos de trayecto y calibre normal. No se observan linfonodos mediastínicos aumentados de tamaño. Fracturas costales múltiples, que comprometen el cuarto arco costal izquierdo, determinando un desplazamiento de 2 mm, y el tercer arco costal derecho, sin desplazamiento significativo. Catéter de quimioterapia en la región pectoral derecha, con extremo distal en la aurícula derecha.
Impresión: Derrame pleural derecho, con signos que sugieran un componente probablemente en contexto de mayor extension de enfermedad de base, respecto a estudio previo disponible.. Atelectasia completa del lóbulo inferior derecho. Fracturas costales bilaterales, del cuarto arco costal izquierdo y del tercer arco costal derecho.